TC de tórax

Antecedentes:
Control de cáncer de colon. Se dispone una serie de estudios para comparar el último del 30 de diciembre del 2019.

Descripción de hallazgos:
Tráquea y bronquios permeables. Persisten imágenes de impactación mucosa bronquial distal en segmentos del lóbulo medio y língula, sin variación significativa. Tenues nodulos en vidrio esmerilado bilaterales subcentimétricos, sin cambios significativos. No han aparecido nuevos nódulos. No se observa focos de condensación, derrame pleural ni pericárdico. No han aparecido linfonodos mediasticos mayores a 10 mm. Corazón de tamaño y normal. Sin derrame pericárdico. Grandes vasos mediastínicos de trayecto y calibre conservado. Placas parietales calcificadas en el arco aórtico y aorta descendente. Estructura ósea torácica sin lesiones destructivas.Cambios degenerativos de columna dorsal. Reservorio de quimioterapia en la región pectoral derecha con extremo distal del catéter en la vena cava superior.

Impresión diagnóstica:
Control de cáncer de colon sin signo de diseminación intra torácica. Persistencia de las imágenes de impactación mucosa y pequeñas opacidades nodulares periféricas en vidrio esmerilado, sin cambios significativos. Ateromatosis aórtica y de vasos supraaórticos.